Hallazgos:
Se logra adecuado contraste a nivel de arteria pulmonar y ramas segmentarias. No se observan defectos de llene sugerentes de trombos. Arteria pulmonar a nivel de la bifurcación de calibre normal. Cámaras cardiacas de tamaño normal, sin desviación de septo y con relación VD/VI menor a 1. Árbol tráqueo-bronquial principal permeable. Grandes vasos mediastínicos de trayecto y calibre normal. Condensación bibasales en contexto de hipoventilación. Derrame pleural laminar bilateral. No se observa linfonodos mediastínicos aumentados de tamaño. Cambios postquirúrgicos en relación a lecho tiroideo. No se observan colecciones.. En cortes de abdomen se identifica vesícula con cálculo calcificado.

Impresión diagnóstica:
Examen negativo para tromboembolismo pulmonar. Derrame pleural laminar bilateral. Condensación atelectásica basal bilateral. Colelitiasis